Tomografía computada de tórax

Hallazgos:
Tráquea y bronquios principales permeables. Discreto tapones mucosos en bronquios subsegmentarios y discreto rellene bronquiolar distal en segmento de ambos lóbulos superiores e inferiores. Bronquiectasias cilíndricas en segmento de ambos lóbulos superiores y segmento superior de ambos lóbulos inferiores, mayor en lóbulo superior derecho. Determinan leve mosaico perfusión. Bandas lineales parenquimatosas asociado a granulomas calcificados adyacentes, de carácter cicatricial. No se identifican áreas de condensación. En serie espiratoria se observa retención aérea bilateral. No hay evidencia de derrame pleural. Leve engrosamiento pleural adyacente cambio cicatricial en lóbulo superior derecho de 4 mm de espesor. Corazón de tamaño normal. Arteria pulmonar de calibre conservado. Aorta de calibre y trayecto normales, con pequeñas placas de ateroma calcificadas en las paredes. Vena cava superior y tronco vasculares supraaórticos sin lesiones. No se identifican adenopatías mediastínicas ni axilares. Linfonodo calcificado periesofágico. Pared torácica sin lesiones. Cálculos al interior de la vesícula biliar, de 11 mm. Granulomas calcificados hepáticos. No se identifican lesiones óseas.

Impresión diagnóstica:
Bronquiectasias asociado a cambios cicatriciales pulmonares bilaterales, compatibles con secuelas de TBC de acuerdo a antecedentes clínicos. Signos de obstrucción de la vía aérea distal. Colelitiasis.